Informe de TC de tórax

Hallazgos:
Árbol tráqueo-bronquial principal permeable, traquea con morfología en vaina de sable, de pared engrosada y con calcificaciones, con respeto de su cara posterior. Bronquios lobares y segmentarios de aspecto corrugado y con lumen irregular. Pulmones hipoinsuflados. No se observan imágenes de condensación o neumotórax. Derrame pleural laminar derecho asociado a fina atelectasia de segmentos declives del lóbulo inferior derecho. Bandas densas en el aspecto anterior del lóbulo medio y língula. Atelectasias subsegmentarias en LM y língula. La aorta ascendente mide 47 mm y el tronco de la arteria pulmonar 22 mm. No se observa linfonodos mediastínicos aumentados de tamaño. Corazón de tamaño aumentado. No se observa derrame pericárdico. Catéter venoso yugular izquierdo, con su extremo insinuado en vena cava superior.

Impresión:
Alteración de la via aerea de predominio central, plantea secuela inflamatoria por ejemplo de policondritis recidivante. Dilatación de aorta ascendente.